Tomografía computada de tórax
Descripción de hallazgos: Aorta torácica permeable, de trayecto tortuoso, sin flap de disección ni hematoma intramural. Presenta extensas placas de ateroma parietales predominantemente hipodensas, la mayoría ulceradas en el arco y en la aorta descendente. Destaca saliente de perfil hacia el aspecto posterior de la aorta descendente proximal, a este nivel tiene un diámetro máximo de 42 mm (similar a estudio de octubre de 2018). No se observa alteraciones del tejido adiposo circundante ni extravasación del medio de contraste, tampoco derrame pleural. Orígenes de los troncos supraaórticos permeables, elongados y dilatados, también con placas de ateroma parcialmente calcificadas. La raíz aórtica tiene un diámetro máximo de 39 mm en la región sinusal. El origen de las arterias coronarias es normal, con dominancia derecha. Tronco arterial pulmonar de calibre normal, sin trombos en sus ramas principales. Corazón de tamaño normal, extensas calcificaciones en el anillo mitral y en las arterias coronarias. No se observa derrame pericárdico. No se observa adenopatías. Vía aérea principal permeable, de paredes engrosadas de forma difusa. Bronquiectasias cilíndricas bibasales. No se observa focos de condensación ni nódulos pulmonares de carácter sospechoso. Ascenso leve del hemidiafragma izquierdo. Esqueleto torácico sin lesiones de carácter agresivo.
Impresión: Extensa ateromatosis aórtica, coronaria y de troncos supraaórticos, con imagen de úlcera penetrante en aorta descendente proximal, sin signos de sangrado activo. Bronquiectasias bibasales.